Tomografía computada de tórax

Hallazgos:
Árbol traqueo-bronquial principal permeable. Leve enfisema paraseptal bilateral de predominio en los lóbulos superiores. Opacidades en vidrio esmerilado y bandas parenquimatosas subpleurales de distribución periférica en todos los lóbulos pulmonares. Superficies pleurales y pericardio sin alteraciones. Corazón de tamaño normal. Grandes vasos mediastínicos de trayecto y calibre normales. Leve ateromatosis del arco aórtico y del tronco arterial braquiocefálico. No se observan linfonodos mediastínicos mayores a 10 mm. Esqueleto torácico sin lesiones traumáticas ni de aspecto agresivo. Pequeña hernia hiatal. Disminución difusa de la densidad hepática.

Impresión:
Hallazgos altamente sugerentes de neumonía por COVID-19. Leve enfisema paraseptal bilateral. Pequeña hernia hiatal. Esteatosis hepatica.